TOMOGRAFÍA COMPUTADA DE TÓRAX

HALLAZGOS:
Se logra adecuado contraste a nivel de arteria pulmonar y ramas segmentarias. No se observan defectos de llene sugerentes de trombos. Arteria pulmonar a nivel de la bifurcación de calibre normal, mide 30 mm. Cardiomegalia. Relacion VD/VI menor a 1. Ateromatosis calcica de arterias coronarias. Árbol tráqueo-bronquial principal permeable. Grandes vasos mediastínicos de trayecto y calibre normal. Moderado derrame pleural bilateral, asociado a atelectásicas de ambos lóbulos inferiores, y el segmento lingular del LSI. No se observa linfonodos mediastínicos aumentados de tamaño.

IMPRESIÓN:
Examen negativo para tromboembolismo pulmonar. Moderado derrame pleural bilateral, asociado a atelectásicas de ambos lóbulos inferiores, y el segmento lingular del LSI. Ateromatosis calcica de arterias coronarias.